Descripción de hallazgos:
Examen técnicamente adecuado, con buena opacificación de la arteria pulmonar y sus ramas. No se observa defectos de llene en el árbol arterial pulmonar compatibles con Trombos. Tronco de la arteria pulmonar mide 25 mm de diámetro. Cámaras cardíacas de tamaño conservado, con relación VD/ VI menor a 1. Grandes vasos mediastínicos de trayecto y calibre normales. Ateromatosis cálcica en la raíz aórtica, arco aórtico y aorta descendente. Ateromatosis cálcica de arterias coronarias. Árbol traqueo-bronquial principal permeable. No se observa focos de condensación ni nódulos sospechosos. Atelectasias bibasales. Esqueleto torácico sin lesiones traumáticas ni destructivas.

Impresión:
Examen sin evidencia de tromboembolismo pulmonar. Ateromatosis aortocoronaria.